Antecedentes: Cáncer de páncreas. Se dispone estudio previo 4-5-19 para comparar.
Descripción de hallazgos: Vía aérea principal permeable. No se observa focos de condensación. Enfisema paraseptal y moderado centrolobulillar bilateral. Mínimo retículo subpleural bilateral y enfisema focal en el segmento superior del lóbulo inferior derecho, este último con algunos focos de relleno alveolar pequeños periféricos, sin cambios. Tampoco presentan variaciones significativas de nódulos nodulillos pulmonares periféricos bilaterales. Aumento de tamaño de la opacidad alveolar focal del segmento basal posterior del lóbulo inferior izquierdo, mide 17 mm y medía de 12 mm. Atelectasias lineales bibasales. Pericardio fino y no se observa derrame pleural. Calcificación subpleural basal derecha. Corazón aumentado de tamaño, por dilatación de las cavidades derechas, el septo interventricular se encuentra desplazado hacia la izquierda. Dilatación de aorta ascendente de hasta 45 mm de diámetro, tronco de la arteria pulmonar de 24 mm de diámetro. Ateromatosis aórtica y coronaria. Linfonodo paracardíaco derecho de 7 mm y en cadena mamaria interna izquierda de 6 mm, mayores que en estudio previo. Espondilosis dorsal. No observo lesiones óseas traumáticas o destructivas en el esqueleto torácico. Reservorio de quimioterapia pectoral derecho, con extremo de catéter en vena cava superior.
Impresión: Aumento de tamaño de una opacidad pulmonar focal del lóbulo inferior izquierdo. Restantes nódulos pulmonares se encuentran estables respecto a estudio previo. Pequeñas adenopatías paracardíaca derecha y en cadena mamaria interna izquierda, de leve mayor tamaño. Moderado enfisema pulmonar. Dilatación de la aorta ascendente, similar a previo. Ateromatosis aorto-coronaria. Dilatación de cámaras cardíacas derechas.